Informe de TC de tórax

Hallazgos:
Aorta torácica La válvula presenta morfología tricúspide, con moderada calcificación y engrosamiento de sus velos. Medidas (mm): Anillo de 19,2 x 18,5 Área 294 mm2 perímetro 61,5 mm Senos de Valsalva 26 Unión sino-tubular 21 Aorta ascendente 37 Aorta descendente 16 Distancia tronco izquierdo -anillo : 14 Distancia c. derecha - anillo : 13 Mejor proyección de trabajo estimada: Oblicua anterior izquierda 23°, craneal 27° Aorta abdominal Presenta un diámetro máximo de 15 mm, y un diámetro mínimo de 10 mm calcificacion: Severa en segmento infrarrenal Los grandes vasos (tronco celíaco, arterias mesentéricas superior e inferior, y arterias renales) se encuentran permeables, con placas cálcicas. Placa ateromatosa de la aorta infrarrenal de superficie irregular con una ulceración de 5 mm. Arterias ilíacas diámetro mínimo (mm.) Derecha Iliaca común : 7 Iliaca externa : 7 Femoral común : 6.5 Izquierda Iliaca común : 7 Iliaca externa : 7 Femoral común : 6.5 Arterias ilíacas grado de calcificación: (0-3) Derecha Iliaca común : 1 Iliaca externa : 1 Femoral común : 1 Izquierda Iliaca común : 1 Iliaca externa : 1 Femoral común : 1 Arterias ilíacas grado de tortuosidad: (0-3) Derecha Iliaca común : 1 Iliaca externa : 1 Femoral común : 0 Izquierda Iliaca común : 1 Iliaca externa : 1 Femoral común : 0 Otros hallazgos:

Impresión:
Accesos vasculares iliofemorales de amplitud suficiente.